Hallazgos:
Examen limitado por artefacto de movimiento respiratorio y adquisición en espiración. Tráquea y bronquios principales permeables. Se ha retirado el tubo traqueal. Escasas secreciones en el tercio superior. Mejor expansión pulmonar de ambos lóbulos inferiores, actualmente con atelectasia parcial subsegmentaria basal derecha. No se han agregado focos de condensación. Nódulo sólido del segmento apical del LSD (imagen 53), sin cambios en su tamaño y morfología. Derrame pleural derecho leve, de menor cuantía. Se ha resuelto el derrame pleural izquierdo. Grandes vasos mediastínicos de trayecto y calibre habituales. Ateromatosis aórtica y supra aórtica. Se ha retirado el catéter venoso yugular derecho. Persiste defecto de llene hipodenso endoluminal de 9 x 5 mm adyacente a su pared anterior. Se ha instalado un catéter venoso epicutáneo subclavio derecho con extremo distal en vena cava superior. Catéteres venosos izquierdos sin cambios. Corazón de tamaño normal, sin derrame pericárdico. Calcificaciones coronarias. Adenopatías diafragmáticas anteriores derechas sin cambios. No se observa linfonodos mediastínicos aumentados de tamaño. Sonda enteral con extremo distal en el cuerpo gástrico. Estructura ósea sin lesiones de aspecto agresivo. Nódulo tiroideo derecho sin cambios.

Impresión:
Derrame pleural derecho de menor cuantía y resolución del derrame izquierdo, con mejor expansión de ambos lóbulos inferiores. Persiste pequeño trombo pericatéter yugular derecho. Resolución del mínimo derrame pericárdico. Resto del estudio sin cambios.